Informe de TC de tórax
Descripción de hallazgos: Examen técnicamente adecuado, con buena opacificación de la arteria pulmonar y sus ramas. No se observan defectos de llene en el árbol arterial pulmonar compatibles con trombos. Tronco de la arteria pulmonar aumentado de tamaño, mide hasta 30 mm. Corazón aumentado de tamaño, con relación VD/VI < 1. Grandes vasos mediastínicos sin alteraciones. Placas ateromatosas calcificadas aórticas, en vasos supraaórticos y coronarios. Clips quirúrgicos en mediastino.. No se observan linfonodos mediastínicos aumentados de tamaño. Leve derrame pleural bilateral. Pericardio sin alteraciones. Árbol traqueo-bronquial principal permeable. No se observan imágenes de condensación. Numerosos opacidades nodulares centrolobulillares bibasales predominantemente en base derecha. También se observan algunos pequeños nódulos calcificados, de predominio basal derecho. Esqueleto torácico sin lesiones de aspecto agresivo. Suturas metálicas de esternotomía continuas. Nódulo suprarrenal derecho, no caracterizable en este estudio no dirigido.
Impresión: Examen sin evidencias de tromboembolismo pulmonar. Cardiomegalia. Dilatación de la arteria pulmonar. Leve derrame pleural bilateral. Ateromatosis aórtica y coronaria. Opacidades nodulares bibasales de predominio derecho, de aspecto inflamatorio-infeccioso. Nódulo suprarrenal derecho, de aspecto indeterminado.